TC de tórax
Hallazgos: Árbol tráqueo-bronquial principal permeable. Grandes vasos mediastínicos de calibre normal. Defectos de llene bien delimitados y leve dilatación en ramas segmentarias basales posterior, lateral y medial del lobulo inferior derecho. Aorta toracica elongada y con finas placas de ateroma calcificadas. Pulmones bien insuflados, sin sombras de condensación, nódulos periféricos de base pleural de 12 mm basal posterior del LID y de 13 mm. lingular inferior. No se observa derrame pleural. Múltiples linfonodos mediastínicos paratraqueales inferiores no confluentes e inferiores a 10 mm. de diámetro. Corazón de tamaño normal.
Impresión: Tromboembolismo pulmonar sin signos de sobrecarga del VD. Pequeños nódulos periféricos que en este contexto sugieren infartos pulmonares.